Informe de TC de tórax

Hallazgos:
Vía aérea principal permeable. No se observa focos de condensación. Algunas bandas atelectásicas en los lóbulos inferiores, língula y lóbulo medio. Minimo enfisema centro lobulillar en los lóbulos superiores. No se observa derrame pleural. Grandes vasos mediastínicos de calibre conservado. Corazón de tamaño normal. Linfonodos mediastínicos de tamaño habitual. Finas calcificaciones parietales aórticas.

Impresión:
Mínimo enfisema pulmonar. Ateromatosis aórtica leve.